Tomografía computada de tórax
Hallazgos: Signos de lobectomía media e inferior derecha. Vía aérea principal permeable. No se observa focos de condensación. Pequeño nódulo de 3 mm en el pulmón derecho (imagen 159), sin cambios. No han aparecido otros nódulos. Mínima cantidad de líquido pleural en el receso costovertebral derecho, de menor cuantía, de aspecto residual postquirúrgico. Superficie pleural lisa. Grandes vasos mediastínicos permeables y de calibre conservado. Corazón de tamaño normal. Mínima cantidad de líquido pericárdico. No se observa adenopatías mediastínicas ni hiliares. No se observa nódulos en relación al lecho quirúrgico. Esqueleto torácico sin lesiones infiltrativas.
Impresión diagnóstica: Pequeño nódulo pulmonar derecho, estable en tamaño. Disminución del derrame pleural derecho residual.